TC DE TÓRAX
HALLAZGOS: En el territorio vascular pulmonar no se observan defectos de llene que sugieran tromboembolismo. El tronco de la arteria pulmonar es de calibre normal, mide 2.5 cm. y la relación ventrículo derecho-ventrículo izquierdo es menor de 1. Tráquea y bronquios principales permeables. Engrosamiento de paredes bronquiales en las regiones centrales que puede estar dado por edema o cambios inflamatorios. Leve derrame pleural bilateral, asociado a condensación subpleural basal posterior. Pequeño foco de condensación periférico en el segmento lateral del lóbulo inferior derecho. Ateromatosis aórtica y de arterias coronarias. Clips quirúrgicos de re-vascularización miocárdica , las imágenes de by pass visibles en las regiones proximales se observan permeables. Mínima cantidad de gas en el mediastino. Moderado enfisema subcutáneo bilateral mayor a izquierda.
IMPRESIÓN DIAGNÓSTICA: Examen negativo para tromboembolismo pulmonar. Leve derrame pleural bilateral asociado a condensación atelectásica en los lóbulos inferiores. El engrosamiento de paredes bronquiales puede corresponder a cambios inflamatorios. Ateromatosis aórtica y arterias coronarias. Cambios postquirúrgicos. Enfisema subcutáneo mayor a izquierda.